TOMOGRAFÍA COMPUTADA DE TÓRAX

DESCRIPCIÓN DE HALLAZGOS:
Árbol traqueo-bronquial principal permeable, con engrosamiento difuso de las paredes bronquiales. No se observa focos de condensación ni nódulos de carácter sospechoso. Banda atelectásica subsegmentaria en el LII. Superficies pleurales y pericárdica sin alteraciones. Corazón de tamaño normal. Grandes vasos mediastínicos de calibre y trayecto normales. Calcificaciones en las arterias coronarias Linfonodos mediastínicos e hiliares levemente aumentados de tamaño. Esqueleto torácico sin lesiones traumáticas ni infiltrativas evidentes. Espondilosis en los segmentos dorsales bajos. Nódulos tiroideos en ambos lóbulos, el de mayor tamaño de15 mm a izquierda.

IMPRESIÓN:
Linfonodos hiliares y mediastínicos levemente aumentados de tamaño. Nódulos tiroideos bilaterales.